TC de tórax
Descripción de hallazgos: Examen técnicamente adecuado, con buena opacificación de la arteria pulmonar y sus ramas. No se observan defectos de llene en el árbol arterial pulmonar compatibles con trombos. Tronco de la arteria pulmonar de 26 mm de diámetro. Cardiomegalia, a expensas de cavidades izquierdas, principalmente aurícula izquierda, con relación VD/VI < 1. Grandes vasos mediastínicos sin alteraciones. No se observan linfonodos mediastínicos aumentados de tamaño. Superficies pleurales y pericardio sin alteraciones. Árbol traqueo-bronquial principal permeable. Pulmones sin imágenes de condensación. Tenues áreas en mosaico difuso bilateral y leve engrosamiento del intersticio axial. Nódulo de 5 mm en el segmento anterior del lóbulo superior derecho. Nódulo de 3 mm en el segmento lateral del lóbulo medio. Bandas atelectásicas subsegmentarias basales izquierdas y en la língula. Opacidades lineales irregulares basales dado posiblemente por fenómenos hipoventilatorios. En imágenes de abdomen superior se observa hígado de contornos nodulares con prominencia del lóbulo izquierdo. Esqueleto torácico sin lesiones traumáticas ni infiltrativas evidentes.
Impresión: Examen sin evidencias de tromboembolismo pulmonar. Cardiomegalia, a expensas de cavidades izquierdas, principalmente aurícula izquierda. Algunos signos de edema intersticial. Nódulos pulmonares de naturaleza indeterminada. Signos de daño hepático crónico.